TOMOGRAFÍA COMPUTADA DE TÓRAX
HALLAZGOS: Se obtuvo adecuada representación del territorio arterial pulmonar con la inyección de medio de contraste, el tronco de la arteria pulmonar es de calibre normal. Se demuestra adecuada permeabilidad hasta el nivel segmentario sin evidencias de trombos, ramas disminuidas de calibre ni otras alteraciones en este territorio. La tráquea se ve permeable, presentando un área de estenosis relativa por debajo de la glándula tiroides, donde alcanza un diámetro transverso de 9,4 mm, el cual hacia distal aumenta hasta 1,9 cm. Bronquios principales permeables. En cuanto al parénquima pulmonar ha aumentado el compromiso difuso ya visible en examen previo, caracterizado por abundantes bronquiectasias y bronquioloectasias, opacidades reticulares gruesas e intralobulillares, líneas e interfases irregulares y escasas áreas de aumento de la densidad en vidrio esmerilado, que se distribuyen en la periferia y son más evidentes en las bases, con respeto relativo del seno costofrénico derecho, y sin evidente panalización. No se observa derrame pleural. Aorta torácica de calibre normal. Presencia de numerosos linfonodos prevasculares, paratraqueales superiores e inferiores, ya evidente en estudio previo, sin evidencias de confluencia nodal. No hay derrame pericárdico.
IMPRESIÓN DIAGNÓSTICA: Examen sin evidencias de tromboembolismo pulmonar actual. Enfermedad pulmonar difusa, que según antecedentes correspondería a una vasculitis, y que ha aumentado respecto a control previo. Estenosis relativa del diámetro coronal de la tráquea cérvico-torácica probablemente en relación a sitio de traqueostomía, de carácter leve.